Hallazgos. Válvula aórtica de morfología bicúspide bicomisural con rafe derecha - izquierda. Gruesas calcificaciones de los velos valvulares, con score de calcio de 4852 UA. Leve ateromatosis cálcica en la aorta ascendente, con pequeñas calcificaciones posteriores. La mínima distancia entre esternón y pericardio es de 9 mm. Los restantes segmentos de la aorta también presentan algunas placas de ateroma parcialmente calcificadas. Las medidas aórticas son las siguientes: Anillo valvular de 30 x 22 mm Senos de Valsalva de 33 x 38 x 34 mm. Unión sinotubular de 31 x 34 mm. Aorta ascendente de 44 x 47 mm. Arco transverso de 27 x 26 mm. Istmo de 24 x 25 mm. Aorta descendente proximal de 22 x 23 mm. Aorta descendente supradiafragmática de 24 x 27 mm. No se identifica hematomas murales ni flap de disección. Arterias subclavias permeables y de calibre conservado. Cámaras cardíacas de tamaño normal. Hipertrofia ventricular izquierda difusa con espesor miocárdico septal de 19 mm y pared lateral de 12 mm. Calcificaciones en arterias coronarias. El origen de las arterias coronarias es normal. Menor calibre del territorio arterial pulmonar izquierdo. Leve dilatación de arterias bronquiales izquierdas. Vía aérea principal permeable, con engrosamiento leve difuso de las paredes bronquiales. Bronquiectasias quísticas del lóbulo inferior izquierdo asociadas a menor volumen lobar. Hiperexpansión compensatoria del lóbulo superior izquierdo, el que presenta menor calibre de estructuras vasculares, especialmente en la língula. Bronquiectasias cilíndricas en el segmento lingular inferior y escasas en el lóbulo inferior derecho. No se identifica áreas de condensación ni nódulos de carácter sospechoso. No se observa derrame pleural. Arteria pulmonar de 27 mm. Tronco vasculares supraaórticos con leve ateromatosis cálcica no obstructiva. Tiroides aumentada de tamaño, con nódulos bilaterales de hasta 13 mm. No se observan adenopatías mediastínicas. No se identifica lesiones óseas destructivas. Lesión quística simple cortical renal izquierda de 23 mm.
Impresión: Válvula aórtica bicúspide con signos de valvulopatía. Dilatación de la aorta ascendente. Hipertrofia ventricular izquierda. Ateromatosis aortocoronaria. Atelectasia cicatricial del lóbulo inferior izquierdo y algunos signos de bronquiolitis constrictiva del pulmón izquierdo. Bocio nodular.